TC de tórax
Hallazgos: Árbol traqueo-bronquial principal permeable. Pulmones adecuadamente insuflados, sin imágenes de condensación ni nódulos sólidos mayores a 4 mm. Enfisema paraseptal y centro lobulillar de predominio para los lóbulos superiores con algunas bullas de hasta 50 mm de diámetro mayor Superficies pleurales y pericardio sin alteraciones. Corazón de tamaño normal. Se observan defectos de llene parcial en ramas de la arteria pulmonar para el lóbulo inferior derecho , comprometiendo arteria para el segmento basal anterior , medio y posterior compatibles con trombos. Tronco de la arteria pulmonar de 22 mm de diámetro. Cámaras cardiacas de tamaño conservado, con relación VD/VI < 1. Grandes vasos mediastínicos sin alteraciones. No se observan linfonodos mediastínicos aumentados de tamaño. Esqueleto torácico sin lesiones traumáticas ni infiltrativas evidentes. Engrosamiento parietal, irregular en la curvatura menor, mide 75 x 21 mm, de aspecto neoplasico , asociada a conglomerado adenopatico de hasta 38 mm de diámetro menor
Impresión: Tromboembolismo pulmonar agudo con compromiso de arterias segmentarias para el LID sin signos de sobrecarga del ventrículo derecho Moderado enfisema pulmonar Engrosamiento parietal de aspecto neoplásico en la curvatura menor gástrica , en correlación con diagnostico de referencia